Tomografía computada de tórax
Antecedentes clínicos: Obs tromboembolismo pulmonar.
Hallazgos: En el territorio vascular pulmonar en no se observan defectos de llene que sugieran trombos. Disminución de la vascularización en segmentos basales del lóbulo inferior derecho lo que impresiona estar en relación con disminución de volumen de este lóbulo. El tronco de la arteria pulmonar es de calibre normal, mide 29,8 mm. Corazón de tamaño normal. La relación VD - VI es menor de 1. Aorta torácica de trayecto y calibre conservado. Vía venosa en vena cava superior. Corazón de tamaño normal. No se observan adenopatías hiliares o mediastínicas. Tráquea y bronquios permeables. Disminución de volumen del lóbulo inferior derecho. No se observan focos de condensación. Banda atelectásica basales derechas. No se observa derrame pleural. Aumento atenuación en vidrio esmerilado en el lóbulo superior derecho inespecífico. Estructura ósea sin lesiones destructivas o infiltrativas.
Impresión diagnóstica: Examen sin hallazgos sugerentes de tromboembolismo pulmonar. Vidrio esmerilado inespecífico del lóbulo superior derecho que podría ser de origen inflamatorio. Disminución de volumen del lóbulo inferior derecho y bandas atelectásica basales.